TC de tórax
Hallazgos: Adecuado contraste de arteria pulmonar y ramas principales. No se observa defectos de llene sugerentes de trombos. El tronco de la arteria pulmonar se encuentra aumentado de calibre, mide aproximadamente 32 mm. Corazón aumentado de tamaño, con crecimiento de cavidades derechas. No se identifican imágenes sugerentes de trombos intracardíacos. Aorta permeable y de calibre conservado. Leve derrame pericárdico. En la actualidad no se identifican linfonodos cervicales inferiores, mediastínicos ni hiliares aumentados de tamaño, persistiendo algunos linfonodos aumentados de tamaño en las regiones axilares respecto de examen previo. Pulmones sin imágenes de condensación ni nódulos. No se observa derrame pleural ni neumotórax. Signos de tiroidectomía derecha. Imágenes hipodensas hepáticas de hasta 4 mm, que pueden corresponder a quistes.
Impresión diagnóstica: Examen sin evidencias de tromboembolismo pulmonar. Aumento de calibre de la arteria pulmonar. Cardiomegalia con crecimiento de cavidades derechas. Leve derrame pericárdico.